TOMOGRAFÍA COMPUTADA DE TÓRAX
HALLAZGOS: Adecuada opacificación de arteria pulmonar y sus ramas principales, no identificando defectos de llene sugerentes de trombos. Corazón de tamaño normal, con adecuada relación de las cámaras ventriculares. Tronco de la arteria pulmonar levemente dilatado, mide 32 mm. Resto de los grandes vasos mediastínicos de calibre normal. Superficies pleurales y pericardio sin alteraciones. Vía central principal permeable. Numerosos focos de condensación y opacidades en vidrio esmerilado periféricos y peribroncovasculares, que comprometen todos los lóbulos pulmonares y muestran cierto predominio hacia el aspecto posterior de los lóbulos inferiores. Se asocia engrosamiento liso septal y algunas bandas parenquimatosas paralelas a la superficie pleural hacia las bases pulmonares. No se observan adenopatías mediastínicas. Esqueleto torácico sin lesiones agresivas.
IMPRESIÓN: Hallazgos altamente sospechosos de neumonía Covid 19. Estudio negativo para tromboembolismo pulmonar. Leve dilatación de la arteria pulmonar.